Informe de TC de tórax

Hallazgos:
Tráquea y bronquios de calibre normal, permeables. Leve dilatación bronquial en lóbulo medio y lóbulo inferior derecho. Persisten relativamente estables en tamaño los focos de relleno alveolar de baja densidad basales derechos, se acompañan de algunas opacidades parcheadas en vidrio esmerilado y engrosamiento septal liso. Algunas imágenes nodulares bibasales también estables. No se observa derrame pleural en la actualidad. Corazón levemente aumentado de tamaño. Calcificaciones coronarias. Arteria pulmonar y aorta de calibre normal, con placa ateroma parcialmente calcificadas en la pared. Adenopatías de 9 mm en hilio pulmonar derecho sin cambios. Linfonodos periesofágicos superiores, subaórticas y paraaórticos de 7 mm que no han variado de tamaño respecto del control previo. Múltiples adenopatías axilares de hasta 15 mm, estables. Se han agregado adenopatías retropectorales izquierdas de 10 mm. Procesos expansivos mamarios izquierdos de 48 mm, siendo previamente de 38 mm y otro de 35 x 31 mm (vs 35 x 20 mm) en el plano muscular pectoral lateral. Se ha incrementado el engrosamiento del plano cutáneo y subcutáneo. Nódulos mamarios derechos, sin variación significativa de tamaño. Leve a moderada cantidad de líquido sinovial glenohumeral derecho. Reservorio quimioterapia pectoral derecho con catéter cuyo extremo distal se ubica en vena cava superior. No se han agregado lesiones óseas destructivas.

Impresión diagnóstica:
Resolución del derrame pleural bilateral. Progresión del compromiso neoplásico mamario izquierdo. Signos de sinovitis glenohumeral derecha. Resto sin cambios.